INFORME DE TC DE TÓRAX
HALLAZGOS: Tráquea y bronquios permeables. El hemitórax derecho disminuido de volumen secundario a una lobectomía previa. El pulmón derecho se observa en gran parte condensado y atelectásico similar al estudio anterior, con imágenes quísticas e hidroaéreas superiores sin cambios. No se observan evidentes focos de necrosis. Persiste un derrame pleural derecho sin variaciones. En el hemitórax izquierdo se visualizan cambios secundarios a neumonitis actínica central. Han disminuido las opacidades en vidrio esmerilado y de relleno alveolar visualizados previamente. El derrame pleural izquierdo persiste de leve cuantía, sin variaciones. Corazón y grandes vasos sin cambios. Vía venosa en la vena cava inferior. No se observan adenopatías hiliares o mediastínicas. Suturas metálicas esternales. Estructura ósea sin lesiones destructivas o infiltrativas.
IMPRESIÓN: Condensación, lesiones quísticas superiores y atelectasia pulmonar derecha sin variaciones significativas. Derrame pleural derecho sin cambios. Disminución de los focos de relleno alveolar y vidrio esmerilado del pulmón izquierdo. Leve derrame pleural izquierdo.